Tomografía computada de tórax
Hallazgos: Árbol tráqueo bronquial de calibre conservado, permeables. Catéter venoso central ingresando por vena yugular derecha con extremo a nivel de vena cava superior. Vasos supra aórticos de configuración habitual. Arteria pulmonar a nivel del tronco aumentada de calibre hasta 3.4 cm. Ateromatosis del arco aórtico y de aorta descendente. No observo linfonodos mediastínicos aumentados de volumen. Se identifica ascenso gástrico en mediastino anterior con sonda enteral con su extremo distal a nivel infra hepático. No se observa colecciones adyacentes a él. Existe moderada cantidad de enfisema de partes blandas en mediastino anterior, región axilar, región para vertebral izquierda y región axilar derecha. Corazón aumentado de tamaño. Leve neumotórax a derecha. Campos pulmonares regularmente expandidos . En base pulmonar derecha se observa algunas opacidades en vidrio esmerilado e imagen de condensación en el segmentos basales derechos, asociado a leve cantidad de derrame pleural ipsi lateral .
Impresión: Cirugía de Ca de esofágico con ascenso gástrico sin evidencias de colecciones adyacentes al sitio quirúrgico. Enfisema de partes blandas y de la región anterior del mediastino como cambios post quirúrgicos. Condensaciones incipientes basal derecha que pueden estar en el contexto de un proceso infeccioso en evolución. Cardiomegalia. Ateromatosis aórtica.